TC de tórax

Antecedentes:
Carcinoma tímico operado. Obs bronquiectasias.

Hallazgos:
Atelectasia cicatricial en la región medial del lóbulo superior izquierdo. Atelectasia parcial del lóbulo medio con leve dilatación bronquial, sin cambios. Persisten algunas dilataciones bronquiales cilíndricas de los lóbulos inferiores, sin variaciones significativas y sin hallazgos inflamatorios actuales. Superficies pleurales normales. No se observan nódulos pulmonares sospechosos. Superficies pleurales normales. Aorta torácica y arteria pulmonar de calibre conservado. Corazón de tamaño normal. Linfonodos mediastínicos e hiliares de tamaño normal. No se observan masas mediastínicas. Estructura ósea sin lesiones destructivas o infiltrativas.

Impresión diagnóstica:
Dilataciones bronquiales cilíndricas basales sin variaciones. Atelectasia parcial del lóbulo medio sin cambios. Cambios actínicos mediales en el lóbulo superior izquierdo.